Informe de TC de tórax
Hallazgos: Se logra adecuado contraste a nivel de arteria pulmonar y ramas segmentarias. Se observan defectos de llene sugerentes de trombos a nivel de tronco lobar inferior izquierdo, ramas segmentarias basales y rama segmentaria para el segmento lingular. La rama interlobar derecha se ve disminuida de calibre y con trombo excéntrico. Arteria pulmonar a nivel de la bifurcación de calibre normal, de 26 mm. Ventriculo derecho levemente aumentado de tamaño con respecto al izquierdo, sin desviación de septo y con relación VD/VI mayor a 1. Árbol tráqueo-bronquial principal permeable. Grandes vasos mediastínicos de trayecto y calibre normal. Pulmones bien insuflados, sin imágenes de condensación. Bandas parenquimatosas multiples en ambas bases. La atenuación del parenquima pulmonar es inhomogenea. En lóbulo inferior izquierdo hay una opacidad bien delimitada periferica basal posterior, cuyas caracteristicas sugieren atelectasia redonda, y dos nodulos de 7 y 5 mm. En segmento basal posterior derecho hay un nodulo de 6 mm. No se observa derrame pleural. No se observa linfonodos mediastínicos aumentados de tamaño.
Impresión: Tromboembolismo bilateral, con signos de sobrecarga de cavidades derechas. Cambios sugerentes de secuelas de tromboembolismo (disminución de calibre rama interlobar derecha y atenuación pulmonar en mosaico), se sugiere descartar hipertensión pulmonar. Nódulos pulmonares bilaterales de naturaleza indeterminada.